TC de tórax
Hallazgos: Árbol tráqueo-bronquial principal de calibre normal y permeable. Pulmones bien insuflados, sin condensación ni nódulos. No hay derrame pleural ni neumotórax. Aorta toráxica, troncos arteriales supra aorticos y arteria pulmonar de calibre normales. Corazón de tamaño normal, sin derrame pericardico. No se observa linfonodos mediastínicos mayores a 10 mm.
Impresión: Examen sin hallazgos patológicos.